Informe de TC de tórax
Hallazgos: Adecuada representación de la aorta torácica, la que muestra una prótesis valvular bien posicionada, la aorta ascendente es de calibre normal, presentando leve irregularidad, probablemente correspondiente a sitio quirúrgico, sin evidencia de disección o hematomas intramurales. Arco y aorta descendente permeables, de calibre conservado. Arteria pulmonar de calibre normal, permeable en segmentos proximales. Orígenes y segmento proximal de arterias coronarias permeables. Prótesis mitral bien posicionada, crecimiento severo de la aurícula izquierda. Orejuela auricular izquierda permeable. Moderada cantidad de líquido con componente hemático en el saco pericárdico, con extensión a la región retroesternal, conformando un hematoma a este nivel. Esternotomía con cerclaje de alambre íntegro. Derrame pleural bilateral de moderada cuantía, con atelectasia pasiva de los lóbulos inferiores. Traquea y bronquios principales permeables, pulmones parcialmente insuflados, con escasas opacidades periféricas en lóbulos superiores, inespecífica. Leve neumomediastino en la región epipericárdica bilateral. Drenajes mediastínicos subcifoídeos bien posicionados. Vía venosa supraclavia derecha con extremo distal en vena cava superior, catéter doble lumen yugular izquierdo, con extremo distal insinuado en la aurícula derecha.
Impresión: Sin evidencia de síndrome aórtico agudo ni tromboembolismo pulmonar. Material hemático en la región retroesternal y saco pericárdico, representando cambios post quirúrgicos. Derrame pleural bilateral moderado, con atelectasia pasiva de los lóbulos inferiores. Opacidades pulmonares periféricas en lóbulos superiores, inespecíficas.